TC de tórax
Hallazgos: Examen técnicamente adecuado, con buena opacificación de la arteria pulmonar y sus ramas. No se observan defectos de llene en el árbol arterial pulmonar compatibles con trombos. Tronco de la arteria pulmonar de 29 mm de diámetro. Cámaras cardiacas de tamaño conservado, con relación VD/VI < 1. Restantes grandes vasos mediastínicos de trayecto calibre habitual. Ateromatosis calcificada aórtica leve. Adenopatías paratraqueales superior e inferior derechas, subaórticas, paratraqueales inferiores izquierdas, hiliares bilaterales y subcarinales de hasta 14 mm. Superficies pleurales y pericardio sin alteraciones. Árbol traqueo-bronquial principal permeable. Dilatación bronquial en ambas bases. Múltiples opacidades en vidrio esmerilado de distribución predominantemente periférica, con compromiso de todos los lóbulos pulmonares, asociado a focos de condensación en el segmento apical y posterior del LSD, basal posterior del LID, apicoposterior del LSI. superior y basal posterior del LII. El compromiso del parénquima pulmonar es de aproximadamente un 60-70%. Esqueleto torácico sin lesiones de aspecto agresivo.
Impresión: Examen sin evidencias de tromboembolismo pulmonar. Neumonía multifocal, con características altamente sugerentes de neumonía por COVID 19. Adenopatías mediastínicas. Leve ateromatosis aórtica.